TC DE TÓRAX
HALLAZGOS: Árbol tráqueo-bronquial principal permeable. Grandes vasos mediastínicos de trayecto y calibre normal. Pulmones bien insuflados, sin imágenes de condensación. Nódulos de 3 mm en segmento lingular inferior de LSI y basal lateral del LII. Engrosamiento pleural bilateral en placas calcificadas más acentuado en lóbulos superiores, compromiso de superficies diafragmaticas. No se observa derrame pleural. No se observa linfonodos mediastínicos aumentados de tamaño. Corazón de tamaño normal. Nódulos tiroídeo, el mayor a derecha de 9 mm.
IMPRESIÓN DIAGNÓSTICA: Múltiples placas pleurales calcificadas compatibles con enfermedad pleural por exposición a asbestos. Pequeños nódulos pulmonares de naturaleza indeterminada. Nódulos tiroídeos.